Hallazgos: Árbol tráqueo-bronquial principal permeable. Defecto de llene en las ramas segmentaria y subsegmentarias de la arteria del segmenta anterior del LSD, sugerente de trombo. Arteria pulmonar a nivel de la bifurcación de calibre normal. Cámaras cardiacas de tamaño normal, sin desviación de septo y con relación VD/VI menor a 1. Grandes vasos mediastínicos de trayecto y calibre normal. Calcificaciones parietales aorticas y en coronaria izquierda. Parénquima pulmonar sin focos de condensación. Atelectasia del lóbulo medio, sin signos de obstrucción bronquial. Pequeños nódulos menores de 2-3 mm ubicados en ambos lóbulos superiores, sin cambios. Leve-moderado derrame pleural izquierdo que ha aumentado al comparar con examen previo. No se observa linfonodos mediastínicos aumentados de tamaño. Corazón de tamaño normal. Leve cantidad de líquido pericárdico. Cambios degenerativos en columna dorsal.
Impresión: TEP de la rama segmentaria y subsegmentaria de la arteria del segmento anterior del LSD. Sin signos de sobrecarga del ventrículo derecho. Atelectasia del lóbulo medio. Derrame pleural izquierdo con leve aumento al comparar con examen previo. Micronodulos bilaterales de naturaleza indeterminada, estables. Ateromatosis calcica de la Aorta y coronaria izquierda. Leve derrame pericárdico.